TC de tórax

Hallazgos:
Tráquea y bronquios principales permeables. No se observan focos de condensación. Nódulo calcificado de 2 mm apical derecho, benigno. No se observa otros nódulos pulmonares. No se observa derrame pleural ni pericárdico. Pequeño defecto diafragmático posterior izquierdo, con herniación de tejido adiposo, sin cambios. Corazón de tamaño conservado. Grandes vasos mediastínicos permeables y de calibre conservado. Linfonodos mediastínicos, hiliares y axilares de tamaño conservado. No se observan lesiones óseas de aspecto agresivo. Cambios degenerativos dorsales medios.

Impresión:
Examen sin evidencia de diseminación torácica.